Hallazgos: Árbol traqueo-bronquial principal permeable. Foco de condensación y vidrio esmerilado, asociado con áreas con broncograma aéreo en el segmento posterior y apical del lóbulo superior derecho y en el segmento lateral del lóbulo medio derecho. Se identifican tres nódulos pulmonares, dos de 3 mm en el segmento basal posterior del lóbulo inferior derecho y en el segmento lateral del lóbulo medio derecho y uno de 5 mm subpleural en el segmento basal posterior del lóbulo inferior izquierdo. Superficies pleurales y pericardio sin alteraciones. Corazón de tamaño normal. Grandes vasos mediastínicos de trayecto y calibre normales. No se observan linfonodos mediastínicos aumentados de tamaño. Esqueleto torácico sin lesiones traumáticas ni infiltrativas evidentes. Incidentalmente se observa colelitasis.
Impresión: Foco de condensación en el lóbulo superior y segmento lateral del lóbulo medio derecho. Considerar etiología infecciosa como primera posibilidad. Nódulos pulmonares bilaterales, de naturaleza indeterminada. Colelitiasis.